TC de tórax

Antecedentes clínicos:
Obs tromboembolismo pulmonar.

Hallazgos:
Regular cantidad de contraste en el territorio vascular pulmonar y artefactos de movimiento. En éstas condiciones no se observan defectos de llene que sugieran trombos. El tronco de la arteria pulmonar es de calibre normal. Corazón de tamaño normal. La relación VD - VI es menor de 1. Aorta torácica de trayecto y calibre conservado. No se observan linfonodos mediastínicos e hiliares aumentados de tamaño. Tubo traqueal bien situado. Vía venosa con extremo en vena cava superior. Sonda enteral avanzada al abdomen. Bandas atelectásicas basales bilaterales y leve derrame pleural algo mayor izquierda. Tubo de drenaje pleural en el tercio superior del hemitórax izquierdo siguiendo la cisura mayor. No se observa neumotórax. Pequeña colección pleural superior izquierda, de menor volumen que en estudios previos.

Impresión:
Examen parcialmente limitado, sin hallazgos sugerentes tromboembolismo pulmonar o sobrecarga ventricular derecha. Derrame pleural bilateral leve.